Informe de TC de tórax
Hallazgos: Árbol traqueo-bronquial principal permeable. No se observa imágenes de condensación ni nódulos sospechosos. Pequeños granulomas calcificados. Nódulo pulmonar pericisural poligonal (imagen 167, serie 1), de aspecto de linfonodo intrapulmonar. Superficies pleurales sin alteraciones, sin derrame. Pericardio sin alteraciones. Corazón de tamaño normal. Grandes vasos mediastínicos de trayecto y calibre conservados. No se observa linfonodos mediastínicos aumentados de tamaño. Esqueleto torácico sin lesiones traumáticas ni infiltrativas.
Impresión diagnóstica: Control de cáncer rectal. Examen sin evidencias de diseminación torácica secundaria.